Informe de TC de tórax

Hallazgos:
Árbol tráqueo-bronquial principal permeable. Grandes vasos mediastínicos de trayecto y calibre normal. No se visualizan imágenes de condensación ni nódulos pulmonares mayores de 3 mm No se observa derrame pleural. Adenopatías mediastinicas prevasculares y cervicales inferiores de hasta 11 mm. Adenopatía axilar izquierda de 11 mm. Adenopatías retrocrurales y en la cadena mamaria derecha. Ganglio supraclavicular derecho de 9 mm. Corazón de tamaño normal. No se observan lesiones óseas toráxicas destructivas.

Impresión:
Adenopatías mediastínicas prevasculares, retrocrurales, axilar izquierda y cadena mamaria derecha.